TC de tórax
Hallazgos: Traquea y bronquios principales permeables. Enfisema centrolobulillar y paraseptal, de predominio bi apical y bulas superiores, sin cambios respecto a examen previo. Prótesis en esófago toráxico hasta la unión gastro esofágica con contenido en su interior, sin signos de migración. Ha disminuido la colección hidroaérea adyacente al aspecto lateral derecho de la prótesis, la cual actualmente mide aproximadamente 1.7 x 2.0 x 7.7 cm en sus ejes mayores. La masa esofágica periprotésica ha aumentado de tamaño al comparar con estudio previo, sin embargo sus límites se confunden con la colección y con los ganglios mediastínicos adyacentes. Derrame pleural derecho de menor cuantía que en examen previo. Pleura derecha engrosada y con pequeñas placas calcificadas. Bandas atelectásicas en segmentos basales del lóbulo inferior derecho. Grandes vasos mediastínicos de trayecto y calibre conservado. Corazón de tamaño normal. Pericardio con leve cantidad de líquido. Placas de ateroma calcificadas en aorta torácica. El resto de los ganglios mediastínicos e hiliares derechos sin cambios significativos.
Impresión: Neoplasia de esófago con endoprótesis. Control de colección hidroaérea periesofágica de menor volumen que en examen previo. Disminución del derrame pleural derecho. Adenopatías mediastinicas e hiliares derechas. Enfisema pulmonar. Ateromatosis aórtica.